Tomografía computada de tórax

Hallazgos:
Se logra adecuado contraste a nivel de arteria pulmonar y ramas segmentarias. No se observan defectos de llene sugerentes de trombos. Arteria pulmonar a nivel de la bifurcación de calibre normal. Mide 25 mm. Restantes vasos mediastínicos de calibre normal. Escasas calcificaciones parietales aórticas. Cámaras cardiacas de tamaño normal, sin desviación de septo y con relación VD/VI menor a 1. Traquea y bronquios principales permeables. No se observan imágenes de condensación ni nódulos pulmonares. Escasas bandas atelectásicas bibasales. Quiste de aspecto enfisematoso de 7 mm en el segmento lateral del LM. No se observa linfonodos mediastínicos aumentados de tamaño. No se observa derrame pleural ni pericárdico. Bocio intratorácico, predominantemente a derecha. Quiste hepático de 12 mm es segmento III-IV. Probable aneurisma calcificado de arteria esplénica de 14 mm. Estructura ósea sin hallazgos significativos.

Impresión diagnóstica:
Examen negativo para tromboembolismo pulmonar. Ateromatosis aórtica. Bocio intratorácico.